TC de tórax

Hallazgos:
Tráquea y bronquios principales permeables. Pulmones poco insuflados. En el campo pulmonar derecho se observa múltiples nódulos subpleurales, que miden entre 2 y 13 mm, este último ubicada en lóbulo inferior (imagen 213). Extenso engrosamiento nodular neoplásico de la pleura derecha asociado a derrame pleural derecho, con escaso material denso en la cavidad pleural ¿pleurodesis?. Campo pulmonar izquierdo muestra enfisema leve y opacidades intersticiales basales, no se observan masas o nódulos a izquierda. En el mediastino se identifican adenopatía subcarinal de 10 mm. Corazón y los grandes vasos son de calibre normal. Ateroma cálcico leve de la aorta torácica y arterias coronarias. Corazón de tamaño conservado. Se observan múltiples lesiones escleróticas óseas costales y vertebrales sugerentes de implantes.

Impresión:
Implantes pulmonares y pleurales derechos, asociado a derrame pleural derecho. Localizaciones secundarias óseas múltiples. Enfisema pulmonar leve asociado a fibrosis. Ateromatosis cálcica aórtica y coronaria. Adenopatías mediastínicas.